Informe de TC de tórax

Hallazgos:
Traquea y bronquios permeables, de calibre normal. No se observan focos de condensación ni nódulos sospechosos. Superficies pleurales normales, sin derrame. Aorta torácica y arteria pulmonar de calibre conservado. Corazón de tamaño normal. Linfonodos hiliares y mediastínicos de tamaño normal. No se identifican lesiones óseas. Pequeña lesión lipomatosa en el músculo infraespinoso derecho.

Impresión diagnóstica:
Examen sin hallazgos sugerentes de diseminación en el tórax.